Informe de TC de tórax

Hallazgos:
Se observa numerosas fracturas costales a izquierda, con desplazamiento de aquellas a nivel del arco posterior de la 7°, 8° y 9° . Derrame pleural izquierdo de gran cuantía con contenido hiperdenso en su espesor compatible con contenido hemático. Herniación de tejido adiposo epiploico hacia la cavidad pleural izquierda a través de defecto en la cúpula frénica. Árbol traqueo bronquial principal permeable. Abundantes placas calcificadas en las paredes aórticas y sus ramas. Calcificaciones en arterias coronarias. Algunos linfodos paratraqueales calcificados. Condensación de la casi totalidad del pulmón izquierdo posiblemente por atelectasia pasiva secundaria al derrame pleural de gran cuantía. En el lóbulo inferior derecho y lóbulo medio se observa algunas imágenes lineales y nódulos calcificados de aspecto residual.

Impresión:
Hemotórax izquierdo. Hernia diafragmática izquierda. Ateromatosis cálcica aortica y coronaria. Fracturas costales izquierdas.